Hallazgos:
Árbol traqueo bronquial principal permeable. Enfisema paraseptal bilateral. Bandas parenquimatosas periféricas en los segmentos anteriores de los lóbulos superiores. Tenue vidrio esmerilado subpleural en los lóbulos inferiores, mayor a derecha. Opacidades pulmonares alargadas de aspecto atelectásico en el segmento basal lateral del lóbulo inferior izquierdo y en el lóbulo medio. Foco de relleno alveolar en la región medial del segmento superior del lóbulo inferior izquierdo, con micronódulos satélite. Otras imágenes micronodulares en relación a las cisuras y peribroncovasculares principalmente en los lóbulos superiores. Dos nódulos sólidos en el segmento anterior de lóbulo superior izquierdo, mayor de 9 mm. No se observa derrame pleural. Imágenes nodulares con densidad de partes blandas en relación a los arcos costales derechos medios e inferiores. Corazón de tamaño conservado. Pericardio sin alteraciones. Grandes vasos mediastínicos de trayecto y calibre conservado. Múltiples conglomerados adenopáticos comprometiendo todas las estaciones nodales mediastínicas, además de las regiones cervicales bajas, axilares, hiliares y retropectorales, las de mayor tamaño se ubican en las regiones retrocurales. No se observa lesiones óseas traumáticas ni destructivas. Glándula tiroides aumentada de tamaño en forma difusa.

Impresión:
Extenso compromiso adenopático cervical, mediastínico e hiliar bilateral, lo que, asociado a compromiso micronodular pulmonar perilinfático puede estar en contexto de un síndrome linfoproliferativo. Lesiones de partes blandas subcostales derechas, de naturaleza indeterminada, pudieran corresponder a adenopatías. Foco de relleno alveolar del lóbulo inferior izquierdo. Nódulos pulmonares izquierdos de naturaleza indeterminada. Enfisema pulmonar.